TC de tórax

Hallazgos:
Árbol traqueo bronquial principal de calibre normal y permeable. Los pequeños nódulos descritos en la cisura menor y el subpleural basal izquierdo no presentan cambios. No se observan nuevos nódulos. No hay derrame pleural ni neumotórax. Aorta torácica y troncos arteriales supraaórticos de calibre normales y permeables. El tronco de la arteria pulmonar se observa discretamente dilatado (3,3 cm). Corazón de tamaño normal, sin derrame pericárdico. No se identifican adenopatías mediastínicas. Cateter de quimioterapia con su extremo distal en vena cava superior.

Impresión:
Nodulos pulmonares estables en tamaño. Dilatación del tronco de la arteria pulmonar